Descripción de hallazgos:
Aorta torácica de trayecto conservado en todos sus segmentos. Pequeñas placas de ateroma calcificadas en aorta ascendente y arco aórtico. Medidas de la aorta: Segmento Medida (mm) Anillo valvular aórtico 29 x 20 Porción sinusal 42 x 40 x 39 Unión sino-tubular 38 x 37 Aorta ascendente proximal 37 x 36 Aorta ascendente distal 33 x 31 Arco aórtico transverso 32 x 31 Arco aórtico distal 30 x 26 Istmo 26 x 26 Aorta descendente 28 x 26 Tronco de la arteria pulmonar de 28 mm de diámetro. Corazón de tamaño normal. Ateromatosis cálcica de arterias coronarias. Cambios por mama condensación coronaria. El puente LIMA a la DA y aortocoronario a la circunfleja permeables. Linfonodos mediastínicos de tamaño normal. Superficies pleurales y pericardio sin alteraciones. Árbol traqueo-bronquial principal permeable. Pulmones adecuadamente insuflados, sin imágenes de condensación ni nódulos. Leve retículo y vidrio esmerilado periférico bilateral, mayor hacia las bases. No se observa panalización y bronquiectasias por tracción. Leve enfisema paraseptal. Esqueleto torácico sin lesiones. Alambres de estenotomía continuos.

Impresión diagnóstica:
Leve dilatación de la raíz aortica. Leve enfisema pulmonar. Retículo y vidrio esmerilado periférico sugerente de enfermedad intersticial relacionada al tabaco. Ateromatosis aorto- coronaria.